Tomografía computada de tórax

Descripción de hallazgos:
Examen técnicamente adecuado, con buena opacificación de la arteria pulmonar y sus ramas. No se observan defectos de llene en el árbol arterial pulmonar compatibles con trombos. Tronco de la arteria pulmonar de 28 mm de diámetro. Cámaras cardiacas de tamaño conservado, con relación VD/VI < 1. Grandes vasos mediastínicos de trayecto y calibre normales. Leve ateromatosis aórtica y de vasos supraaórticos. No se observan linfonodos mediastínicos mayores de 10 mm. No se identifica derrame pleural ni pericárdico. Árbol traqueo-bronquial principal permeable. Pulmones sin imágenes de condensación. Nódulos pulmonares sólidos en el lóbulo medio y en el segmento basal lateral del lóbulo inferior derecho, de 4 y 6 mm respectivamente (imagen 184 y 188). Nódulo en vidrio esmerilado de 4 mm en el segmento apicoposterior del lóbulo superior izquierdo (imagen 76). Atelectasias subsegmentarias lineales basales izquierdas. Esqueleto torácico sin lesiones traumáticas ni infiltrativas evidentes. Cambios degenerativos de la columna dorsal.

Impresión diagnóstica:
Examen sin evidencias de tromboembolismo pulmonar. Ateromatosis aórtica y de vasos supraaórticos. Nódulos pulmonares sólidos, de naturaleza indeterminada. Se sugiere controlar en seis meses. Atelectasias subsegmentarias lineales basales izquierdas